HALLAZGOS:
Árbol traqueo-bronquial principal permeable. Moderado enfisema centrolobulillar y paraseptal difuso, de predominio en ambos lóbulos superiores, similar a estudio previo. Nodulo mixto de 18 mm en el lobulo medio que retrae la cisura menor, con componente solido mal definido . Nódulo pulmonar sólido en el segmento apical del lóbulo superior derecho, mide 7 mm (imagen 65), de similares características en comparación a estudio previo. No se observan otros nódulos pulmonares. Superficies pleurales y pericardio sin alteraciones. Corazón de tamaño normal. Grandes vasos mediastínicos de trayecto y calibre normales. Ateromatosis cálcica aórtica. No se observan linfonodos mediastínicos aumentados de tamaño. No se observan lesiones óseas infiltrativas. Cambios degenerativos de la columna dorsal. Hemangioma del cuerpo vertebral de T5 y T6. Calcificación puntiforme en mama izquierda.

IMPRESIÓN DIAGNÓSTICA:
Nodulo pulmonar mixto sospechoso de lesión neoplásica. Nodulo solido de naturaleza indeterminada en el LSD Moderado enfisema pulmonar. Ateromatosis aórtica.